Tomografía computada de tórax

Hallazgos:
Árbol traqueo-bronquial principal permeable. Pequeño foco de relleno alveolar en lóbulo medio, con distribución perilobulillar. Extensa alteración difusa del parénquima pulmonar caracterizada por imágenes nodulares, pequeñas, centrolobulillares, de predominio en tercio medio y bases pulmonares, con relativo respeto por los segmentos apicales, confluentes en la base izquierda, de configuración en árbol en brote, algunas áreas con engrosamiento bronquial. Escasos focos de atenuación en vidrio esmerilado. Moderado enfisema pulmonar, de predominio centrolobulillar, más evidente en ambos lóbulos superiores. No se observa derrame pleural. Corazón aumentado de tamaño, impresiona a expensas de ventrículo izquierdo. Leve derrame pericárdico. Grandes vasos mediastínicos de trayecto y calibre normales. Linfonodos paratraqueales de hasta 10 mm no confluentes, posiblemente reactivos. Esqueleto torácico sin lesiones.

Impresión:
Extensa bronquiolitis exudativa, con algunos focos de condensación en lóbulo medio y base izquierda, adenopatías mediastínicas reactivas. Moderado enfisema pulmonar. Miocardiopatía dilatada, con leve derrame pericárdico.